Informe de TC de tórax
Descripción de hallazgos: Se logra adecuada opacificación de la arteria pulmonar, la que es de calibre normal a nivel de su tronco principal. No se identifican defectos de llene endoluminales sugerentes de trombos. Árbol traqueo bronquial principal permeable. Pulmones hipo insuflados con bandas atelectásicas en ambos lóbulos inferiores. No se observan focos de condensación pulmonar. Existen algunas áreas de engrosamiento septal. Derrame pleural bilateral de moderada cuantía asociado a atelectasias pasivas bibasales, mayor a derecha. No hay evidencia de neumotórax. Vasos mediastínicos principales de configuración habitual, con múltiples placas ateromatosas parcialmente calcificadas aórticas. Calcificaciones en las arterias coronarias. Corazón aumentado de tamaño en forma global, con marcada dilatación de la aurícula izquierda, con un diámetro transverso de 4,8cm y antero posterior de 7,8cm. Se observa en ella defectos de llene endoluminales, de contornos bien definidos, uno en su aspecto más anterior y otro a nivel de la pared lateral de la orejuela, el primero de ellos con algunas calcificaciones. No hay signos de derrame pericárdico. Se identifica algunas imágenes hipodensas ovaladas en ambos lóbulos tiroideos, la mayor de 12mm a izquierda. Se observan algunos linfonodos mediastínicos para aórticos y aorto pulmonares, no mayores de 10mm. Acuñamiento anterior del cuerpo vertebral D10.
Impresión: Examen negativo para trombo embolismo pulmonar. Marcada dilatación de la aurícula izquierda con trombos intraluminales, uno de ellos parcialmente calcificado. Cardiomegalia global. Ateromatosis aórtica y de las arterias coronarias parcialmente calcificada. Derrame pleural bilateral asociado a atelectasias bibasales, mayor a derecha. Nódulos tiroideos bilaterales que se sugiere estudiar dirigidamente.